Tomografía computada de tórax

Hallazgos:
Examen con el artefacto de movimiento lo que degrada la calidad del estudio Adecuada opacificación de la arteria pulmonar y sus ramas. No se observan defectos de llene en el árbol arterial pulmonar compatibles con trombos. Tronco de la arteria pulmonar de 22 mm de diámetro. Corazón de tamaño levemente aumentado, con relación VD/VI < 1. Grandes vasos mediastínicos sin alteraciones. Como variante anatómica de la arteria vertebral izquierda emerge directamente del arco aórtico Ateromatosis cálcica en coronaria izquierda y aorta descendente Catéteres venosos centrales yugular derecho y subclavio izquierdo con sus extremos distales en aurícula derecha. No se observan linfonodos mediastínicos aumentados de tamaño. Leve derrame pleural bilateral, mayor a izquierda, con atelectasias completas de ambos lóbulos inferiores y parcial en lingula. Se observa también algunas atelectasias pasivas del lóbulo superior izquierdo Pericardio sin alteraciones. Tubo traqueal en posición baja, insinuándose hacia el bronquio fuente derecho. Escaso patrón septal liso apical a izquierda e imágenes en vidrio esmerilado hacia ambos lóbulos superiores, con leve engrosamiento del intersticio peribroncovascular. No se observan nódulos mayores a 4 mm ni focos de condensación. Esqueleto torácico sin lesiones traumáticas ni infiltrativas evidentes. Sonda enteral con extremo distal infradiafragmático.. Edema de partes blandas en pared torácica.

Impresión diagnóstica:
Examen técnicamente limitado sin evidencias de tromboembolismo pulmonar. Leve derrame pleural bilateral, mayor a izquierda, con atelectasia completa de ambos lóbulos inferiores y parcial en língula. Tubo traqueal en posición baja, insinuándose hacia el bronquio fuente derecho. Los hallazgos en el parénquima pulmonar impresionan en contexto de edema intersticial pulmonar. Ateromatosis aórtica y coronaria izquierda. Discreta cardiomegalia.